Informe de TC de tórax
Descripción de hallazgos: En el territorio vascular pulmonar no se observan defectos de llene. El tronco de la arteria pulmonar mide 25 mm. Corazón de tamaño normal. La relación VD/VI es menor de 1. Aorta y grandes vasos supraaórticos de calibre conservado. Linfonodos mediastínicos sin alteración. Tráquea y bronquios principales permeables. Secreciones en la tráquea. Condensación y atelectasia de ambos lóbulos inferiores, mayor en el lado izquierdo, con broncograma mucoso. En el lóbulo inferior derecho también se observan algunas opacidades densas de distribución peribronquial rodeada de vidrio esmerilado. Discreto derrame pleural derecho. Sonda enteral avanzada hacia el abdomen. Tubo traqueal bien situado. Vía venosa en vena cava superior.
Impresión diagnóstica: · Sin evidencias de tromboembolismo pulmonar. · Condensación y atelectasia de ambos lóbulos inferiores lo que puede estar dado por aspiración. · Discreto derrame pleural derecho.